Descripción de hallazgos:
Arteria pulmonar de calibre normal, no identificándose defectos de llene en sus ramas principales sugerentes de trombos. Aorta torácica de calibre conservado en todos sus segmentos intratorácicos, sin imágenes sugerentes de flap de disección o hematomas intramurales. Orígenes de los troncos supraaórticos permeables y de calibre normal. Corazón de tamaño conservado. No se observa linfonodos mediastínicos aumentados de tamaño. Superficies pleurales y pericardio sin alteraciones. Árbol tráqueo-bronquial principal permeable. No se observa nódulos mayores a 4 mm. No se identifica imágenes de condensación. No se observa lesiones óseas traumáticas ni destructivas en el esqueleto torácico.

Impresión:
Examen sin hallazgos de significado patológico.